TC de tórax

Descripción de hallazgos:
Vía aérea principal permeable. Pequeños nódulos pulmonares bilaterales, algunos calcificados, estables en tamaño y número. Leve enfisema pulmonar centrolobulillar. Superficies pleurales lisas. No se observa derrame pleural. Corazón de tamaño normal. Grandes vasos del mediastino de calibre normal, permeables. Linfonodos mediastínicos sin cambios, persiste linfonodo paratraqueal izquierdo de 11 mm. Esqueleto torácico sin lesiones traumáticas ni destructivas.

Impresión:
Nódulos pulmonares bilaterales estables en tamaño y número. Leve enfisema centrolobulillar.